Tomografía computada de tórax
Hallazgos: Vía aérea principal permeable. No se identifican focos de condensación ni nódulos sospechosos. Atelectasias subsegmentarias en lóbulo medio, lingula y ambos lóbulos inferiores. Mínimo enfisema centrolobulillar y paraseptal, sin cambios. Persiste ascenso diafragmático bilateral, con disminución de volumen de lóbulos inferiores, con cúpula a nivel del cuerpo vertebral de T9, sin variaciones. No se identifica derrame pleural. Corazón de tamaño normal. Persiste un engrosamiento difuso del pericardio de hasta 3.5 mm, sin derrame asociado, sin cambios. Grandes vasos mediastínicos de calibre y trayecto normales. No se observan adenopatías mediastinicas. Esqueleto torácico sin lesiones destructivas. Leve deformidad bicóncava de cuerpos vertebrales.
Impresión: Ascenso diafragmático bilateral asociado a bandas atelectásicas bibasales, sin variaciones significativas respecto a estudio previo y que puede estar en contexto de un síndrome del pulmón encogido. Engrosamiento pericárdico, sin cambios.